Hallazgos: Árbol traqueo bronquial principal permeable. Moderado enfisema paraseptal y centrolobulillar de predominio en los lóbulos superiores mayor a derecha. Opacidad en vidrio esmerilado difusa bilateral que determina un patrón en mosaico, sin evidencias de atrapamiento aéreo en espiración. Nódulo sólido de 5 mm periférico en el segmento superior del inferior (imagen 59). Otros dos nódulos sólidos de 6 mm (imagen 94) y de 4 mm (imagen 114), ambos en el segmento basal posterior del LID. Granuloma calcificado del lóbulo superior izquierdo de 2 mm, imagen 52 de aspecto benigno. Nódulo de 6 mm (imagen 104) en el segmento antero medial del LII también calcificado. Superficies pleurales y pericárdicas sin alteraciones. Corazón de tamaño normal. Ateromatosis cálcica aórtica y de troncos supra aórticos. Dilatación aneurismática sacular a la altura de istmo con un diámetro máximo de 32 mm. Tronco de la arteria pulmonar de calibre discretamente aumentado, mide hasta 31 mm de diámetro. No se identifican linfonodos mediastínicos aumentados de tamaño. Signos de fracturas antiguas en arcos costales posteriores izquierdas de la séptima, octava y novenas costales posteriores. No se observan otras lesiones óseas traumáticas ni destructivas. Adenoma suprarrenal derecho ni de 19 mm y mielolipoma de 21 mm Quiste tiroideo derecho. Signos de daño renal crónico bilateral.
Impresión: Enfisema pulmonar moderado. Signos enfermedad pulmonar intersticial, con mayor probabilidad relacionada tabaco (RB-ILD o DIP). Pequeños nódulos pulmonares de características indeterminadas. Aumento de calibre de la arteria pulmonar, que pudiera estar en el contexto de hipertensión pulmonar. Ateromatosis cálcica aórtica y de troncos supra-aórticos. Dilatación aneurismática sacular a la altura del istmo aórtico.